Informe de TC de tórax
Hallazgos: Árbol traqueobronquial principal permeable. Pulmones sin imágenes de condensación. Enfisema pulmonar bilateral, de predominio paraseptal apical. No se observan nódulos sospechosos. Bandas atelectásicas subsegmentarias bibasales. Superficies pleurales y pericardio sin alteraciones. Corazón de tamaño normal. Grandes vasos mediastínicos de trayecto y calibre normales. Algunas placas de ateroma calcificadas en pared aórtica, vasos supraaórticos y coronarias. Reservorio de quimioterapia en hemitórax superior izquierdo con catéter venoso subclavio ipsilateral con extremo distal en vena innominada. No se observan linfonodos mediastínicos aumentados de tamaño. Esqueleto torácico sin lesiones de aspecto agresivo.
Impresión: Examen sin evidencias de diseminación torácica de su enfermedad de base. Enfisema pulmonar. Ateromatosis aórtica, de vasos supraaórticos y coronarias.